Informe de TC de tórax
Descripción de hallazgos: Árbol traqueo-bronquial principal permeable, con discreto engrosamiento de las paredes bronquiales de algunas ramas subsegmentarias. No se observan imágenes de condensación ni nódulos sospechosos. Superficies pleurales y pericardio sin alteraciones. Corazón de tamaño normal. Grandes vasos mediastínicos de trayecto y calibre normales. Ateromatosis aortocoronaria. No se observan linfonodos mediastínicos aumentados de tamaño. Se observan al menos tres imágenes hiperdensas inmediatamente cefálicas al bronquio fuente derecho, ¿linfonodos calcificados? Esqueleto torácico sin lesiones. Incidentalmente en el segmento VII del hígado, se observa una lesión focal hipervascular mal definida.
Impresión diagnóstica: Leve engrosamiento de ramas bronquiales subsegmentarias, hallazgo de probable origen inflamatorio-infeccioso Ateromatosis aortocoronaria. Lesión focal hepática hipervascular.